TOMOGRAFÍA COMPUTADA DE TÓRAX
HALLAZGOS: Arbol traqueo-bronquial principal permeable. No se observan focos de condensación ni nódulos pulmonares sospechosos. Leve enfisema y quistes enfisematosos bilaterales. Atelectasia subsegmentaria en el segmento lingular inferior. Superficies pleurales y pericardio sin alteraciones. Corazón aumentado de tamaño a expensas de las aurículas. Grandes vasos mediastínicos de trayecto y calibre normales. Algunas calcificaciones parietales de aorta y tronco supraaórticos. Nacimiento con morfología de “arco bovino” de troncos supraaórticos. No se observa linfonodos mediastínicos aumentados de tamaño. Discreta dilatación esofágica, y pequeña hernia hiatal. Hernia diafragmática póstero-lateral derecha con contenido adiposo. Esqueleto torácico sin lesiones de carácter traumático ni destructivo.
IMPRESIÓN DIAGNÓSTICA: Discreto enfisema pulmonar. Cardiomegalia. Ateromatosis de aorta y troncos supraaórticos. Hernia hiatal pequeña.